Hallazgos: Se obtuvo buena representación del tronco y las ramas de la arteria pulmonar. No se observan defectos de llenado sugerentes de trombos. Calibre del tronco de la arteria pulmonar de 3,2 cm. Corazón de tamaño normal. La relación entre el diámetro del ventrículo derecho y el ventrículo izquierdo es menor a 1. No se observa derrame pericárdico. El calibre de las arterias bronquiales se encuentra dentro de lo normal. Adenopatías hiliares y pretraqueales derechas, y subcarinal, de hasta 13 mm. A nivel del parénquima pulmonar se observan pequeños focos de árbol en brote, de predominio periférico y en lóbulo superior derecho. Pequeñas áreas de enfisema centrolobulillar aisladas en pulmón derecho. Bandas atelectásicas subsegmentarias de lóbulo medio y língula. Línea atelectásica del lóbulo superior derecho. No hay signos de neumotórax o derrame pleural. Nódulo de 6 mm con algunas calcificaciones pequeñas del segmento posterior del lóbulo superior derecho. Nódulo de 4 mm completamente calcificado de 4 mm del segmento anterior del lóbulo superior derecho. Nódulo de 5 mm del segmento lateral del lóbulo superior derecho. Nódulos de 5 y 9 mm del segmento basal medial derecho. Nódulo adosado a la pleura de 4 mm del lóbulo medio. Nódulo de 4 mm del segmento apico posterior izquierdo. Nódulo completamente calcificado de 7 mm lingular.
Impresión: Examen negativo para TEP. Signos de hipertensión pulmonar. Los hallazgos descritos impresionan de origen infeccioso. Considerar tuberculosis. Nódulos pulmonares bilaterales de aspecto indeterminado.